TC DE TÓRAX
HALLAZGOS: Tráquea y bronquios principales permeables. No observo área de condensación ni masas pulmonares. Opacidades lineales de aspecto cicatricial en el segmento superior del lóbulo inferior izquierdo. No hay derrame pleural ni pericárdico. Adenopatía de 10 mm subcarinal. Leve dilatación difusa del esófago torácico. Corazón aumentado de tamaño . Aorta torácica de calibre normal, hay extensas calcificaciones del plano valvular. Adenopatías axilares bilaterales.
IMPRESIÓN: Adenopatías axilares bilaterales. Adenopatía mediastínica. Esclerosis valvular aórtica.